INFORME DE TC DE TÓRAX
HALLAZGOS: Árbol traqueobronquial principal permeable. No se observa focos de condensación ni nódulos sospechosos. Pleuras y pericardio normales. Corazón de tamaño normal. Grandes vasos mediastínicos de calibre y trayecto conservados. No se aprecia linfonodos mediastínicos aumentados de tamaño. Esqueleto torácico sin lesiones traumáticas ni infiltrativas evidentes. Foco de enostosis en cuerpo vertebral de T10 sin cambios.
IMPRESIÓN DIAGNÓSTICA: Examen sin evidencias de diseminación en el tórax.